Descripción de hallazgos:
Se compara con TAC previo del 22 de diciembre de 2010. Persiste gruesa banda parenquimatosa de aspecto atelectásico del lóbulo superior izquierdo. Los dos nódulos del segmento basal lateral del lóbulo inferior izquierdo no presentan variaciones de tamaño, midiendo aproximadamente 7 mm cada uno. No se han agregado nuevos nódulos pulmonares. Árbol traqueo bronquial principal se observa permeable. Placas calcificadas en paredes aórticas. Calcificaciones parietales aórticas y en arterias coronarias. No se observan linfonodos mediastínicos aumentados de tamaño. Persiste el discreto compromiso parenquimatoso de aspecto reticular en la periferia de ambos pulmones, mayor en las regiones basales.

Impresión diagnóstica:
Nódulos pulmonares del segmento basal lateral izquierdo, sin cambios al comparar con estudio previo de diciembre de 2010. Gruesa banda atelectásica en el lóbulo superior izquierdo, sin cambios. Ateromatosis aórtica y de arterias coronarias.